Hallazgos:
Vía aérea central permeable. Pequeños tapones mucosos en bronquiolos subsegmentarios del segmento apicoposterior de LSI. No se observa focos de condensación. Nódulos sólidos calcificados de hasta 5 mm bilaterales (imágenes 215, 262, 273 y 298). Nódulos sólidos de 3 mm en el segmento apical del LSD (imagen 102) y en el segmento apicoposterior de LSI (imagen 110). Otros tres nódulos poligonales subpleurales de hasta un de 5 mm, con aspecto de linfonodos intrapulmonares (imágenes 99, 135 y 297). Leve enfisema paraseptal. Banda atelectásica lingular inferior asociada a algunas bronquiolectasias, de aspecto crónico. No se observa derrame pleural. Corazón de tamaño normal. Calcificaciones de las arterias coronarias. Derrame pericárdico leve-moderado. Engrosamiento concéntrico de la aorta ascendente desde la unión sinotubular hasta el arco aórtico transverso, de hasta 6 mm de grosor, discretamente hiperdenso en adquisición sin contraste y que impresiona realzar tras la medicación del contraste. Grandes vasos mediastínicos son de trayecto y calibre normales. El tronco de la arteria pulmonar es de calibre normal, mide 27 mm. Placas de ateroma parcialmente calcificadas en el arco aórtico y no calcificadas en aorta descendente. Adenopatías parcialmente calcificadas hiliares centrales y segmentarias de hasta 15 mm, mayor a derecha, y otra aortopulmonar de 11 mm. Linfonodo prominente prevascular derecho. Nódulo de 6 mm en el plano dermo-hipodérmico pectoral derecho, inespecífico. No se observa lesiones óseas infiltrativas, hemangioma en cuerpo vertebral T10. Cambios degenerativos multisegmentarios de la columna dorsal.

Impresión:
Hallazgos compatibles con aortitis con compromiso ascendente y parte del arco aórtico. Considerar dentro de los diagnósticos diferenciales arteritis de células gigantes, paraneoplásica o secundaria a drogas. Derrame pericárdico leve-moderado. Adenopatías hiliares centrales y segmentarias parcialmente calcificadas, inespecíficas. Leve enfisema pulmonar. Pequeños nódulos pulmonares bilaterales de naturaleza indeterminada. Ateromatosis aortocoronaria.